TC de tórax

Hallazgos:
Tomografía computada con artefacto de movimiento. Árbol traqueo-bronquial principal permeable. Pulmones adecuadamente insuflados, foco de condensación en el segmento posterior del lóbulo superior derecho, asociado a múltiples pequeñas opacidades nodulares de relleno alveolar bilaterales. Superficies pleurales y pericardio sin alteraciones. Corazón de tamaño normal. Grandes vasos mediastínicos de trayecto y calibre normales. Ateromatosis calcificada del arco aórtico y aorta descendente. Linfoadenopatías pretraqueales, subcarinales e hiliares bilaterales, de hasta 15 mm de diámetro menor Esqueleto torácico sin lesiones.

Impresión:
Foco de condensación del segmento posterior del lóbulo superior derecho, asociado a múltiples pequeñas opacidades nodulares de relleno alveolar bilateral, cuyo origen puede ser el de inflamatorio - Infeccioso. Se sugiere controlar. Adenopatías mediastínicas.